TC de tórax
Descripción de hallazgos: Vía aérea principal permeable, discreto engrosamiento parietal bronquial difuso. Derrame pleural bilateral leve a moderado, mayor a derecha, sin signos de loculación. Atelectasia parcial de lóbulo medio y lóbulos inferiores. No se observa focos de condensación ni nódulos de carácter sospechoso. Catéter central derecho con extremo distal en la unión cavo atrial superior y catéter central periférico derecho con extremo distal en vena cava superior. Tiroides aumentada de tamaño, con un nódulo a derecha. Grandes vasos mediastínicos permeables y de calibre conservado, con placas de ateroma parietales aórticas. Corazón de tamaño normal, calcificaciones en el anillo mitral, válvula aórtica y coronarias. No se observa derrame pericárdico ni adenopatías. Sin lesiones óseas de carácter agresivo.
Impresión diagnóstica: Derrame pleural bilateral mayor a derecha, no complicado. Ateromatosis aortocoronaria. Bocio nodular.